Tomografía computada de tórax
Descripción de hallazgos: Vía aérea principal permeable. No se observa focos de condensación ni nódulos pulmonares mayores de 4 mm. Pequeño nódulo calcificado de 4 mm en segmento basal posterior del lóbulo inferior derecho, benigno. No se observa derrame pleural. Grandes vasos mediastínicos permeables y de calibre conservado. Corazón de tamaño normal. Calcificaciones coronarias y en plano valvular aórtico. Algunos linfonodos mediastínicos menores de 10 mm. Esqueleto torácico sin lesiones infiltrativas. Pequeñas hernias diafragmáticas posteriores con contenido adiposo.
Impresión diagnóstica: Sin evidencias de diseminación secundaria. Ateromatosis coronaria.